Descripción de hallazgos: Cánula traqueal permeable y bien situada. Bronquios principales permeables. Trazas de enfisema centrolobulillar, de predominio en lóbulos superiores. Algunos nódulos en vidrio esmerilado en los lóbulos superiores, periféricos, el mayor de 8 mm del segmento apical del lóbulo superior derecho. Bandas atelectásicas en segmentos posteriores de ambos lóbulos inferiores, con disminución considerable respecto a estudio previo. Mínimo engrosamiento septal liso en lóbulos superiores. Superficies pleurales y pericardio sin alteraciones. Corazón de tamaño normal. Grandes vasos mediastínicos de calibre y trayecto conservado. Algunas placas calcificadas parietales del arco aórtico. No se observan adenopatías mediastínicas. Sonda en esófago torácico con extremo distal del estómago. Cambios quirúrgicos cervicales de laringectomía total, con dos drenajes cervicales. A la derecha se observa una colección líquida con contenido heterogéneo que compromete el plano muscular, con algunas burbujas de gas en su espesor, en su eje mayor en el plano axial, se extiende a través de la fase de los músculos a la región cervical anterior, determina compresión de un segmento de la vena yugular interna. Esqueleto torácico sin lesiones infiltrativas evidentes. Quiste hepático izquierdo.
Impresión diagnóstica: Colección de las partes blandas cervicales inferiores derechas, según lo descrito. Enfisema pulmonar. Bandas atelectásicas en lóbulos inferiores. Nódulos en vidrio esmerilado en lóbulos superiores, con nódulo dominante apical derecho, que se sugiere controlar en tres a seis meses.